Informe de TC de tórax
Hallazgos: Examen técnicamente adecuado, con buena opacificación de la arteria pulmonar y sus ramas. No se observan defectos de llene endovasculares en el árbol arterial pulmonar compatibles con trombos. Tronco de la arteria pulmonar de 23 mm de diámetro. Relación VD/VI < 1. Ambos valores en rango normal. Grandes vasos mediastínicos sin alteraciones. Adenopatías pretraqueales de hasta 12 mm. Corazón de tamaño normal. Pericardio sin alteraciones. Moderado a severo neumotórax izquierdo, asociado a atelectasia del lóbulo inferior del mismo lado. Pulmón derecho bien expandido, con algunas atelectasias subsegmentarias a nivel del lóbulo inferior. Evaluación del parénquima pulmonar limitada debido a artefacto de movimiento. Árbol traqueo-bronquial principal permeable. Esqueleto torácico sin lesiones.
Impresión: Moderado a severo neumotórax izquierdo, asociado a atelectasia del lóbulo inferior del mismo lado. Atelectasias subsegmentarias basales derechas. Examen sin evidencias de tromboembolismo pulmonar.